Tomografía computada de tórax
Hallazgos: Cánula de traqueostomía bien situada. Tráquea y bronquios principales permeables. Ambos pulmones disminuídos de volumen. Foco de condensación cavitado ubicado en el segmento anterior del lóbulo superior derecho, de densidad heterogénea, con centro hipodenso y paredes gruesas. En ambos pulmones existen otros focos de relleno alveolar y nódulos cavitados y no cavitados, la mayoría de distribución al azar, con algunas áreas de opacidad en vidrio esmerilado periférica; algunos se distribuyen en árbol en brote en el pulmón derecho. Destacan algunas nódulos cavitados de hasta 18 mm en la periferia del LSD, también de densidad heterogénea, con un centro de menor densidad, que aparentemente no presentes en radiografías previas. Atelectasias en ambas bases y LM, las basales en relación a derrame pleural de pequeña cuantía, con densidad de líquido. Pericardio impresiona normal, con leve cantidad de líquido. Corazón levemente aumentado de tamaño. Grandes vasos mediastínicos de calibre y trayecto conservado. Ganglios cervicales inferiores, hiliares derechos y paratraqueales derechos de hasta 11 mm en su eje menor. Discreto aumento de densidad del tejido adiposo mediastínico anterior, inespecífico. Esqueleto torácico sin lesiones infiltrativas ni traumáticas evidentes. Cánula de gastrostomía bien situada. Leve aumento de densidad y algunas burbuja de gas en el plano adiposo subcutáneo de la región pectoral izquierda.
Impresión: Neumonía necrotizante del LSD. Nódulos pulmonares bilaterales cavitados y no cavitados según lo descrito, que pueden estar en contexto de una etiología infecciosa y/o corresponder a metástasis. Leve derrame pleural bilateral. Adenopatías mediastínicas e hiliares bilaterales, inespecíficas. Leve cardiomegalia.